Hallazgos: La aorta ascendente es de calibre normal, sin engrosamiento parietal, alcanza un calibre de 2,2 cm. No se observa alteración del calibre ni engrosamiento parietal del arco ni de los troncos supraaórticos. A nivel de la aorta descendente proximal se inicia un engrosamiento de la pared de la aorta, que se extiende hasta la unión toraco-abdominal, y es de similar magnitud que en el estudio precedente, se asocia a una dilatación del tercio medio de la aorta descendente, que alcanza un calibre máximo de 3 cm, lo que no ha variado significativamente respecto al control previo. En el tercio distal de la aorta torácica descendente se ve una disminución de calibre, alcanzando un calibre mínimo de 1,5 cm y lumen permeable, lo que tampoco ha variado respecto a examen previo. Con respecto a las ramas intraabdominales se observa un adecuado calibre y permeabilidad del tronco celiaco, arteria mesentérica superior e inferior y arterias renales, sin engrosamiento parietal de estas ramas descritas ni de la aorta abdominal. No observo derrame pleural ni pericárdico. Corazón de tamaño normal. El tronco de la arteria pulmonar mide 2,4 cm, y se ve adecuada permeabilidad de las ramas principales y segmentarias.
Impresión diagnóstica: Control de enfermedad de Takayasu, que afecta a la aorta descendente torácica, manifestándose por un aneurisma del tercio medio y leve estenosis de su tercio distal, no hay variaciones significativas al comparar con examen previo. Se sugiere mantener control imagenológico con Angio-RM.